Tomografía computada de tórax
Descripción de hallazgos: Árbol tráqueo-bronquial principal permeable. Numerosos nódulos pulmonares sólidos de distintos tamaños, en todos los lóbulos pulmonares, el mayor de 17 mm en el segmento basal posterior izquierdo. No se observan focos de condensación. Grandes vasos mediastínicos de trayecto y calibre normales. La arteria pulmonar mide 29 mm. Escasas placas ateromatosas en la aorta torácica. No se observa derrame pleural. No se observan adenopatías mediastínicas, hiliares ni parietales. Corazón de tamaño normal. Sin derrame pericárdico. Estructura ósea sin lesiones traumáticas o destructivas
Impresión diagnóstica: Nódulos pulmonares bilaterales sugerentes de implantes secundarios.